TOMOGRAFÍA COMPUTADA DE TÓRAX
HALLAZGOS: Vía aérea principal permeable. Leve engrosamiento bronquial bilateral. Opacidades pulmonares en vidrio esmerilado de distribución en parche, de predominio peribroncovascular, en lóbulo medio y lóbulos inferiores. Atelectasias subsegmentarias de los lóbulos inferiores. No se observa derrame pleural ni neumotórax. Grandes vasos mediastínicos de calibre y trayecto conservados. Corazón de tamaño normal. Calcificaciones en arterias coronarias y stent en arteria coronaria descendente anterior. Leve engrosamiento pericárdico. Linfonodos cervicales inferiores, mediastínicos e hiliares bilaterales aumentados de tamaño, los mayores a nivel subcarinal, paratraqueal inferior derecho e hiliares de hasta 12 mm. Calcificaciones en el seno renal derecho de hasta 5 mm compatibles con cálculos, no obstructivas.
IMPRESIÓN: Opacidades parenquimatosas en vidrio esmerilado bilaterales de aspecto inflamatorio-infeccioso. Adenopatías mediastínicas e hiliares bilaterales posiblemente reactivas. Ateromatosis cálcica de arterias coronarias, con stent en arteria descendente anterior. Nefrolitiasis derecha no obstructiva.